Informe de TC de tórax
Descripción de hallazgos: Tráquea y bronquios principales permeables y de calibre normal. Pulmones hipoinsuflados, con atelectasia pasiva de los segmentos basales de los lóbulos inferiores, con leve re-expansión a izquierda respecto a examen previo. Importante resolución de las opacidades en vidrio esmerilado y áreas de consolidación de los lóbulos superior izquierdo, superior derecho y língula. Nódulo de 4 mm en LSD ( imagen 135), sin cambios. Leve a moderado derrame pleural bilateral, sin cambios significativos. Corazón y grandes vasos mediastinicos de calibre y trayecto normal No se observa adenopatías mediastínicas. Sondas enterales cursando por esófago torácico. Catéter yugular izquierdo con extremo distal en vena cava superior. Reservorio en hemitórax derecho con catéter con extremo distal en vena cava superior. Pequeña colección líquida de 21 x 16 mm en el tejido adiposo subcutáneo preesternal, sin cambios significativos.
Impresión: Disminución de los focos en vidrio esmerilado y condensaciones bilaterales. Derrame pleural bilateral sin cambios significativos. Nódulo pulmonar del LSD, sin cambios. Pequeña colección líquida subcutánea preesternal.